TC DE TÓRAX
HALLAZGOS: Árbol tráqueo-bronquial principal permeable. Pulmones sin imágenes de condensación. Pequeño nódulo sólido de 5 mm en el segmento posterior del lóbulo superior derecho (imagen 110), inespecífico. Bandas atelectásicas bibasales. Superficies pleurales y pericardio sin alteraciones. No se observa derrame pleural. Grandes vasos mediastínicos de trayecto y calibre normal. Corazón de tamaño normal. No se observa linfonodos mediastínicos aumentados de tamaño. Múltiples fracturas costales bilaterales con signos de consolidación parcial, que a derecha comprometen los arcos anteriores de la segunda, tercera, cuarta, octava y novena costilla, y los arcos posteriores de la tercera a la octava costilla. A izquierda se observan fracturas lineales con formación de callos óseos en evolución, en el aspecto lateral de la cuarta a la decima costillas. Fractura del tercio distal de la clavícula derecha, no consolidada, con leve distracción de sus segmentos de 4 mm.
IMPRESIÓN DIAGNÓSTICA: Fracturas costales múltiples, con signos de consolidación en evolución. Fractura clavicular derecha, con leve distracción de sus segmentos.